Descripción de hallazgos:
Árbol traqueo-bronquial principal permeable. Pulmones adecuadamente insuflados, sin imágenes de condensación ni nódulos. Superficies pleurales y pericardio sin alteraciones. Corazón de tamaño normal, contactando con la pared anterior del tórax. Grandes vasos mediastínicos de trayecto y calibre normales. No se observan linfonodos mediastínicos aumentados de tamaño. Esqueleto torácico sin lesiones traumáticas. Pequeñas imágenes líticas en manubrio y cuerpo esternal, de aspecto no agresivo. Configuración torácica de tipo pectus carinatum condrogladiolar, con inclinación del cuerpo del esternón con Tilt en 20° abierto hacia la derecha. índice de Haller de 1.8. Marcapasos en región pectoral izquierda con electrodos continuos ubicados en AD y VD. Dos electrodos epicárdicos no conectados al dispositivo.

Impresión:
Configuración torácica de tipo Pectus carinatum Resto del examen sin hallazgos patológicos.